Informe de TC de tórax
Hallazgos: Arteria pulmonar permeable, de calibre normal, mide 26 mm a nivel del tronco, adecuadamente contrastada. No se observan defectos de llene sugerentes de tromboembolismo pulmonar. Aorta permeable, de calibre normal, con algunas placas de ateroma a nivel del arco. Calcificaciones en relación a arterias coronarias. Corazón aumentado de tamaño. No se observa derrame pericardico. No se observan adenopatías mediastínicas. Traquea y bronquios principales permeables. Pulmones hipoinsuflados, no se observan focos de condensación ni masas pulmonares. No se observa derrame pleural ni neumotórax.
Impresión: Examen negativo para tromboembolismo pulmonar. Cardiomegalia. Ateromatosis calcica aortica y coronaria.